HALLAZGOS: No observo adenopatías ni masas mediastínicas, hay escaso remanente tímico, sin evidencia de nódulos ni masas a este nivel. Aorta y arteria pulmonar de calibre normal. Corazón de tamaño conservado. Disminución de la densidad de la sangre. Numerosos linfonodos en ambas regiones infra claviculares y axilares, sin bien no mayores de 10 mm. Pulmones adecuadamente insuflados, sin áreas de condensación ni evidencias de compromiso intersticial. No observo nódulos pulmonares sospechosos.
IMPRESIÓN: Sin evidencias de timoma. No se observa hiperplasia de tejido tímico. Adenopatías en las regiones infra claviculares y axilares bilaterales, no confluentes, inespecíficas. Signos de anemia.